HALLAZGOS: Aorta y arteria pulmonar de calibre normal y permeables. Linfonodos mediastínicos en la región paratraqueal inferior y aortopulmonar, de tamaño inferior a los 10 mm. Vena cava superior e inferior permeables. Corazón de tamaño conservado, no observo alteraciones pericárdicas ni derrame pleural. Tráquea y bronquios principales permeables. Hay innumerables nódulos pulmonares bilaterales distribuidos al azar, entre ellos un nódulo de 12,5 mm y otro nódulo de 11,8 mm cercanos a la cisura menor en el lóbulo medio, y otro nódulo de 14 mm más caudal en este mismo lóbulo. Nódulo de 16 mm en el segmento basal lateral del lóbulo inferior izquierdo. No observo signos de linfangitis. En el cuerpo vertebral T9 se observa una lesión esclerótica mal delimitada de elementos posteriores. No observo fractura patológica.
IMPRESIÓN DIAGNÓSTICA: Control de neoplasia diseminada con múltiples implantes pulmonares bilaterales e implantes óseos según lo descrito. INFORME PACIENTE PROTOCOLO SEGÚN RECIST LESIONES TARGET Nº Órgano Subsitio Medidas (mm) 1 pulmon LSD 12,5 2 pulmon LSD 11,8 3 pulmon LSD 14 4 pulmon LII 16 Sumatoria Total 54,3 LESIONES NO TARGET Nº Órgano Subsitio 1 hueso vertebra dorsal Presente Ä